Tomografía computada de tórax
Hallazgos: Árbol traqueo-bronquial principal permeable. Pulmones adecuadamente insuflados, sin imágenes de condensación ni nódulos. Superficies pleurales y pericardio sin alteraciones. Corazón de tamaño normal. Grandes vasos mediastínicos de trayecto y calibre normales. No se observan linfonodos mediastínicos aumentados de tamaño. Fractura oblicua de 7ª costilla izquierda, sin desplazamiento ni conminución significativos.
Impresión: Fractura oblicua de 7ª costilla izquierda. Resto de examen sin hallazgos de significado patológico.